HALLAZGOS:
Árbol traqueo-bronquial principal permeable, con mínimo engrosamiento de la pared bronquial central. No se identifican imágenes de condensación ni nódulos sospechosos. Se mantienen áreas de vidrio esmerilado de distribución parcheada, peribroncovascular y periférica, disminución significativa del engrosamiento septal basal descrito en examen previo. No se identifica neumotórax. Corazón de tamaño aumentado, con crecimiento de ambas aurículas y del ventrículo izquierdo. Defecto progresivo de llene del contraste en orejuela de auricula izquierda, presumiblemente por flijo lento. Pericardio sin alteraciones. Ateromatosis de las arterias coronarias y stent en arteria coronaria derecha y circunfleja. Arteria pulmonar aumentada de calibre, mide 37 mm. Placas de ateroma calcificadas en arco aórtico, aorta descendente y ramas supraaórticas. Han aumentado en número y tamaño los linfonodos mediastínicos visualizados previamente, se observan 2 adenopatías de 12 y 13 mm respectivamente. Esqueleto torácico sin lesiones traumáticas ni infiltrativas evidentes. Leve espondilosis dorsal.

IMPRESIÓN:
Patrón de vidrio esmerilado difuso, en el contexto es sugerente de neumonía intersticial descamativa. Han disminuido los signos de edema intersticial asociados. Cardiomegalia, cardiopatia coronaria tratada con angioplastias. Ateromatosis aórtica. Signos de hipertensión pulmonar. Adenopatías mediastínicas que han aumentado levemente de tamaño respecto a estudio previo.